Hallazgos: Tráquea y bronquios principales permeables. En control actual ha aparecido una masa pulmonar sólida en el lóbulo superior izquierdo, que mide 47 x 37 en sus diámetros axiales principales x 35 mm en eje cefalocaudal, la cual contacta la pleura y determina leve retracción, comprime y estenosa los bronquios segmentarios adyacentes y presenta algunos pequeños nódulos pulmonares circundantes. Se asocia a la presencia de un conglomerado de adenopatías hiliares ipsilaterales que se continúa con la lesión y que mide hasta 29 mm. Además se identifica otra adenopatía mediastínica paratraqueal inferior izquierda de 12 mm. También han aparecido otros múltiples nódulos pulmonares sólidos bilaterales, el de mayor tamaño de 11 mm (imagen 195). Finas bandas atelectásicas bibasales. Leve enfisema pulmonar centrolobulillar. Mínimo derrame pleural bilateral. No se observa derrame pericárdico. Corazón de tamaño normal. Grandes vasos mediastínicos de calibre y trayecto conservados. Fractura y destrucción del cuerpo vertebral T1, no visible en estudio previo. No se observa otras lesiones óseas infiltrativas ni destructivas evidentes en el esqueleto torácico. Catéter central izquierdo con extremo distal en vena cava superior.
Impresión: Masa pulmonar solida en el lóbulo superior izquierdo de aspecto neoplásico. Considerar también un posible origen primario. Múltiples nódulos pulmonares sólidos bilaterales de aspecto metastásico. Fractura del cuerpo vertebral dorsal alto, posiblemente por compromiso secundario. Adenopatías hiliares y paratraqueales izquierdas. Leve enfisema pulmonar. Mínimo derrame pleural bilateral.